TOMOGRAFÍA COMPUTADA DE TÓRAX
HALLAZGOS: Árbol tráqueo-bronquial principal permeable. Nódulos centrolobulillares, algunos con morfología en "árbol en brote", asociados a áreas parcheadas de vidrio esmerilado a impactaciones mucosas de vía aérea periférica en el segmento posterior del lóbulo superior derecho. Pequeño nódulo subpleural de 6 mm en el segmento basal posterior del lóbulo inferior derecho, sin cambios (imagen 222). Nódulo de 4 mm en segmento ápico-posterior del lóbulo superior izquierdo (imagen 85). Nódulo de 3 mm en el segmento basal posterior del lóbulo inferior derecho (imagen 203). Discreto engrosamiento septal y opacidades periféricas en vidrio esmerilado, en lóbulo superior izquierdo, de menor magnitud que en estudio previo, de aspecto post actínico. Superficies pleurales y pericardio sin alteraciones. Corazón de tamaño normal. Grandes vasos mediastínicos de trayecto y calibre normal. El tronco de la arteria pulmonar mide 27 mm. No se observa linfonodos mediastínicos aumentados de tamaño. Algunos linfonodos hiliares de hasta 7 mm. Cambios postquirúrgicos de mastectomía izquierda. Foco de enostosis de 5 mm en L1, sin cambios. No se observa lesiones óseas de aspecto sustitutivo en el esqueleto torácico visualizado.
IMPRESIÓN: Signos de bronquiolitis infecciosa en lóbulo superior derecho. Pequeños nódulos pulmonares bilaterales, de naturaleza indeterminada.